Informe de TC de tórax

Hallazgos:
Se logra adecuado contraste a nivel de arteria pulmonar y ramas segmentarias. No se observan defectos de llene sugerentes de trombos. Arteria pulmonar a nivel de la bifurcación de calibre normal. Mide 24 mm. Cámaras cardiacas de tamaño normal, sin desviación de septo y con relación VD/VI menor a 1. Árbol tráqueo-bronquial principal permeable. Grandes vasos mediastínicos de trayecto y calibre normal. Pulmones bien insuflados. Presenta retículo periférico y bronquiolectasias sin un claro predominio. Áreas de atenuación en mosaico. No se observa derrame pleural. Adenopatía paratraqueal derecha de 11 mm.

Impresión diagnóstica:
Examen negativo para tromboembolismo pulmonar. Signos de enfermedad pulmonar difusa, que impresiona corresponder a una NSIP